TC DE TÓRAX

DESCRIPCIÓN DE HALLAZGOS:
Tráquea y bronquios principales permeables. Múltiples opacidades en vidrio esmerilado de distribución centro lobulillar que comprometen fundamentalmente el campo pulmonar derecho y lóbulo inferior izquierdo. Bandas atelectásicas bibasales. Derrame pleural derecho de leve cuantía. Aorta y arteria pulmonar permeables de calibre normal. Adenopatía paraaórtica izquierda de 13 mm. Leve dilatación del esófago torácico. Línea de sutura tipo Stappler en el esófago distal. No observo neumotórax. Hay aumento difuso de la densidad del tejido adiposo subcutáneo y mediastínico, con aspecto de edema generalizado.

IMPRESIÓN:
Los hallazgos descritos a nivel del parénquima pulmonar pueden corresponder a manifestación de edema pulmonar. Adenopatía paraaórtica. Leve derrame pleural.